Tomografía computada de tórax
Hallazgos: Árbol tráqueo-bronquial principal permeable. Nódulo pulmonar de 6 mm en vidrio esmerilado (imagen 118) en el segmento lateral del lóbulo medio sin cambios respecto a examen previo. Pequeño nódulo cisural derecho de 2 mm, también sin cambios. No se observan focos de condensación. Escaso enfisema centrolobulillar sin variación. Atelectasia subsegmentaria en el lóbulo inferior izquierdo. Engrosamiento septal en los segmentos mediales de los lóbulos inferiores, probablemente post actínico, sin cambios respecto a examen previo. Corazón de tamaño normal. Grandes vasos mediastínicos de calibre y trayecto habitual. Superficies pleurales y pericardio sin alteraciones. No se observan linfonodos hiliares ni mediastínicos mayores a 10 mm. El linfonodo hiliar derecho actualmente mide 8 mm (previamente 10 mm). Esqueleto torácico sin lesiones infiltrativas. Reservorio subcutáneo pectoral izquierdo con catéter con extremo distal insinuado en aurícula derecha.
Impresión diagnóstica: Nódulos pulmonares derechos sin cambios respecto a estudio previo. Leve disminución de tamaño de linfonodo hiliar derecho. Mínimo enfisema pulmonar.